TC de tórax

Hallazgos:
Examen técnicamente adecuado, con buena opacificación de la arteria pulmonar y sus ramas. Defectos de llenados de ramas subsegmentarias de la arteria para el segmentos basal posterior y lateral izquierdos, posterior del lóbulo superior derecho, anterior del lóbulo inferior derecho. Cámaras cardiacas de tamaño conservado, con relación VD/VI < 1. Grandes vasos mediastínicos sin alteraciones. Tronco de la arteria pulmonar mide 25 mm de diámetro. Árbol traqueo-bronquial principal permeable. Vidrio esmerilado difuso bilateral de predominio periférico, posterior y basal. No se identifican focos de condensación. Enfisema centrolobulillar leve y paraseptal confluente, con una bula de 40 mm en el ápice del pulmón derecho. No se observan linfonodos mediastínicos aumentados de tamaño. Superficies pleurales y pericardio sin alteraciones. Esqueleto torácico sin lesiones de aspecto destructivo. Cambios degenerativos de la columna dorsal y de los segmentos visibles de columna cervical.

Impresión:
Hallazgos imagenológicos sugerentes para neumonía COVID-19. Dentro del los diagnósticos diferenciales se encuentran otras neumonías virales, entre otros. Tromboembolismo pulmonar subsegmentarios bilaterales, sin signos de sobrecarga ventricular. Enfisema pulmonar.